HALLAZGOS: Raíz aórtica de morfología tricúspide. Los diámetros de la raíz aórtica son: Anillo 26 Senos 31 Unión seno tubular 25. Aorta descendente torácica de calibre normal, levemente tortuosa. Aorta torácica de calibre normal, no se identifica hematomas, flaps de disección, ni estenosis. Se observa algunas placas ateromatosas parietales aisladas en la arteria braquicefalica, en arco aórtico y aorta descendente. Que no determinan estenosis significativa. Vasos supraórticos de calibre y trayecto conservados. No se identifica estenosis ni hematomas. Resto de grandes vasos mediastínicos de calibre y trayecto conservados. Árbol traqueo-bronquial principal permeable. No se observa imágenes de condensación ni nódulos sospechosos. Bandas atelectásicas en segmentos basales posteriores y lingular. Superficie pleural y pericardio sin alteraciones. Calcificaciones del anillo aórtico. No se identifica linfonodos mediastínicos aumentados de tamaño. Esqueleto torácico sin lesiones traumáticas ni infiltrativas evidentes. Hernia hiatal.
IMPRESIÓN: Leve enfermedad ateromatosa aórtica.